TC de tórax
Hallazgos: Examen técnicamente adecuado, con opacificación apropiada de la arteria pulmonar y sus ramas. No se observa defectos de llenado en la circulación arterial pulmonar compatibles con trombos. Tronco de la arteria pulmonar de 30 mm. Cámaras cardiacas de tamaño normal, con relación VD/VI < 1. Calcificaciones en el anillo mitral y los velos de la válvula aórtica. No se observa derrame pericárdico. Aorta y vena cava superior de calibre conservado. Ateromatosis aórtica, coronaria y de vasos supraaórticos. Árbol traqueobronquial principal permeable. Focos de condensación periféricos en lóbulos superiores, de predominio a izquierda, asociado a imágenes parcheadas de vidrio esmerilado. Derrame pleural bilateral de moderada cuantía, mayor a derecha, determina atelectasia completa del lóbulo inferior y de parte del lóbulo medio, sin signos de loculación. No se identificaron adenopatías. Cambios degenerativos de la columna dorsal. No se observan lesiones de aspecto agresivo en el esqueleto torácico. Catéter central yugular derecho con extremo distal en vena cava superior. Hemos Ascitis leve a moderada, neumoperitoneo y colección hipodensa en el lecho vesicular, descritos en estudios previos. Drenaje con extremo en el hilio hepático. Signos de edema de las partes blandas de la pared abdominal posterolateral mayor a izquierda.
Impresión diagnóstica: Examen sin evidencias de tromboembolismo pulmonar. Hallazgos altamente sugerentes de neumonía por COVID-19. Derrame pleural bilateral de moderada cuantía. Atelectasia lobar inferior derecha y parcial del lóbulo medio. Ateromatosis aórtica, coronaria y de vasos supraaórticos.